Informe de TC de tórax

Descripción de hallazgos:
Pequeños nódulos pulmonares sin variaciones de tamaño. No se observa aparición de otros nódulos. Imagen pleural quística subpleural izquierda sin cambios. Grandes vasos de configuración y calibre conservado. Cateter de quimioterapia con su extremo distal en vena cava superior. No se observa linfonodos hiliares o mediastínicos aumentados de tamaño. Ateromatosis aórtica. Corazón de tamaño normal.

Impresión:
Control Ca de recto. Pequeños nódulos pulmonares sin variaciones al comparar con estudio previo.